Hallazgos:
Tráquea y bronquios fuentes permeables. Grandes vasos mediastínicos de calibre y trayecto conservado. Corazón de tamaño conservado. Dos tubos pleurales que ingresan por tercer y quinto espacio intercostal derecho y se apoyan en superficie superior y lateral adyacente al lóbulo superior derecho. Neumotórax y derrame derecho leve. Condensación en segmento superior, basal posterior y lateral del lóbulo inferior derecho; y también del segmento posterior del lóbulo inferior izquierdo. Se observan además pequeñas áreas en vidrio esmerilado en ambos lóbulos superiores. Banda atelectásica en lóbulo inferior derecho. Pericardio sin alteraciones. Linfonodos mediastínicos normales. Calcificaciones a nivel del arco aórtico y aorta descendente. En ventana ósea destacan múltiples fracturas costales de segunda a onceava costilla.

Impresión diagnóstica:
Hallazgos compatibles con contusión pulmonar. Neumotórax derecho leve. Derrame pleural derecho leve Múltiples fracturas costales derechas.